Informe de TC de tórax

Hallazgos:
Tubo traqueal a 21mm de la carina. Se observa contenido con densidad de partes blandas en los bronquios para el lóbulo inferior derecho. Condensación y atelectasia del lóbulo inferior derecho y atelectasia de los segmentos posterior del lóbulo superior derecho, basal posterior y lateral del lóbulo inferior izquierdo y subsegmentaria del segmento ántero-lateral ipsilateral. No se observa nódulos mayores a 4mm. Superficies pleurales y pericardio sin alteraciones. Corazón de tamaño normal. Grandes vasos mediastínicos de trayecto y calibre normales. No se observan linfonodos mediastínicos aumentados de tamaño. Esqueleto torácico sin lesiones traumáticas ni infiltrativas evidentes.

Impresión diagnóstica:
Condensación atelectasica del lóbulo inferior derecho. Atelectasia de los segmentos posterior del lóbulo superior derecho, basal posterior y lateral del lóbulo inferior izquierdo y subsegmentaria del segmento ántero-lateral ipsilateral.